Hallazgos: Vía aérea central principal permeable. No se aprecian focos de condensación. Tenues y pequeñas opacidades focales en vidrio esmerilado de predominio periférico y algunas escasas peribronquiales en todos los lóbulos pulmonares. El compromiso parenquimatoso estimado visualmente impresiona menor al 10%. Corazón de tamaño normal. Superficies pleurales y pericardio sin alteraciones. Grandes vasos mediastínicos de calibre y trayecto conservados. Linfonodos mediastínicos menores de 10 mm. Esqueleto torácico sin lesiones agresivas.
Impresión diagnóstica: Hallazgos pulmonares son sugerentes de neumonía covid 19.